TC de tórax

Descripción de hallazgos:
Árbol traqueo-bronquial principal permeable. Se ha instalado tubo endotraqueal, con extremo insinuado en bronquio fuente derecho. Secreciones bronquiales en bronquio derecho. Derrame pleural bilateral de leve cuantía, de densidad liquida, previamente no visible, asociado a atelectasias pasivas de ambos lóbulos inferiores. No se observa foco de condensación ni nódulos mayores a 4 mm No se observa neumotórax. En ramas segmentarias basal posterior del LID y anterior del lóbulo superior derecho, se observa defecto de llene neto, central, hipodenso, compatible con tromboembolismo pulmonar. Corazón aumentado de tamaño a expensas de auriculas. Pericardio fino. Ateromatosis cálcica en el cayado aórtico, aorta descendente, ramas principales y coronarias, tenues calcificaciones en válvula aortica, sin cambios. Grandes vasos mediastínicos de trayecto normal. Dilatación de la aorta ascendente sin cambios y tronco arterial pulmonar, sin cambios. No se observan linfonodos mediastínicos ni hiliares aumentados de tamaño. Sonda enteral con extremo distal avanzado hacia abdomen. Vía venosa subclavia izquierda con extremo distal en vena innominada. Esqueleto torácico sin lesiones traumáticas ni infiltrativas evidentes.

Impresión:
Signos de tromboembolismo pulmonar de nivel segmentario, previamente no visible, no hay evidencia tomográfica de sobrecarga del VD. Derrame pleural bilateral leve , atelectasias pasivas de ambos lobulos inferiores. Dilatación de aorta ascendente y tronco arterial pulmonar, sin cambios. Cardiomegalia Ateromatosis aorto-coronaria